Informe de TC de tórax

Hallazgos:
Árbol traqueobronquial principal permeable. No se identifican focos de condensación ni nódulos pulmonares de aspecto sospechoso. Superficies pleurales y pericardio sin alteraciones. Corazón de tamaño normal. Ateromatosis aórtica con dilatación aneurismática de la aorta ascendente de hasta 45 mm. Dilatación del tronco de la arteria pulmonar, mide hasta 35 mm. No se identifican linfonodos mediastínicos mayores de 10 mm. No se identifican lesiones óseas de aspecto agresivo.

Impresión:
Estudio negativo para neumonía. Ateromatosis aórtica. Dilatación aneurismática de la aorta ascendente. Dilatación del tronco arteria pulmonar, que por este contexto de hipertensión pulmonar.